Descripción de hallazgos: La traquea es prominente. No se observan lesiones endobronquiales. Leve enfisema pulmonar centrolobulillar. Disminución de volumen del lóbulo superior derecho con algunas áreas de aumento de densidad mal definida asociado a leve disminución de calibre del bronquio del lóbulo superior derecho hacia su aspecto distal, sin evidente engrosamiento parietal, angulado hacia anterior. Hiperinsuflación del LID, con engrosamiento bronquial y disminución de la atenuación pulmonar, con algunas zonas también de menor atenuación en el lóbulo medio, parcheadas. Derrame pleural izquierdo leve a moderado, que ocupa la región basal. Atelectasia en las regiones basales del LII y língula asociado al derrame. Grandes vasos mediastínicos de trayecto y calibre normal. Aterosclerosis aórtica y coronaria. Corazón de tamaño normal. No se observan adenopatías mediastínicas. Linfonodos hiliares bilaterales levemente aumentados de tamaño. No se observan lesiones óseas destructivas.
Impresión diagnóstica: Leve enfisema pulmonar. Atelectasia de aspecto cicatricial en el LSD. Signos de bronquiolitis constrictiva, más evidente en el LID. Derrame pleural izquierdo leve a moderado asociado a atelectasia pasiva basal. Aterosclerosis aórtica y coronaria.